Tomografía computada de tórax
Antecedentes: Dolor torácico estudio. Observación síndrome aórtico.
Descripción de hallazgos: Aorta torácica de calibre normal en todos sus segmentos, con un diámetros máximo en aorta ascendente de 27 mm y 26 mm en aorta torácica descendente proximal. Moderada ateromatosis mixta en el arco y aorta torácica descendente. No se identifica flap de disección, hematomas intramurales ni estenosis significativa. Troncos supraaórticos de configuración habitual, permeables, con placas ateromatosas mixtas. Tronco arteria pulmonar de calibre normal. Corazón de tamaño normal. Extensas calcificaciones en vasos coronarios. Pericardio fino, sin derrame. No se observa derrame pleural. Árbol traqueobronquial principal permeable. No se identifican imágenes de condensación. Pequeña opacidad nodular en vía esmerilado de 3 mm en lóbulo superior derecho, inespecífico. No identifico otros nódulos pulmonares mayores de 4 mm. Fino retículo subpleural bibasal inespecífico. Opacidades reticulares y bronquiectasias adyacentes a cambios osteofíticos de la columna dorsal. Quiste aislado subpleural basal derecho de 15 mm. Pequeña adenopatía hiliar derecha de 10 mm. Resto de linfonodos mediastínicos menores de 10 mm. Pequeño linfonodo paracardíaco derecho de 4 mm. Esqueleto torácico sin lesiones agresivas evidentes. Vesícula no distendida, con calcificación en su pared.. Dilatación de la vía biliar extrahepática y del conducto pancreático principal.
Impresión: Extensa ateromatosis de vasos coronarios. Ateromatosis aórtica y de vasos supraaórticos, sin evidencia de disección ni hematomas murales. Pequeño nódulo en vidrio esmerilado derecho, inespecífico. Adenopatía hiliar derecha. Vesícula escleroatrófica. Dilatación de la vía biliar extrahepática y del conducto pancreático principal.